Hallazgos: Tráquea y bronquios permeables y de calibre normal. Nódulo pulmonar en la língula de 8 mm. No se observan focos de condensación. Opacidad hipo ventilatoria basales posteriores bilaterales. Grandes vasos de trayecto y calibre conservado. Placa de ateroma calcificada en aorta. Corazón de tamaño normal. Pericardio sin alteración. Linfonodos mediastínicos de tamaño normal.
Impresión: Nódulo pulmonar en el lóbulo superior izquierdo de naturaleza indeterminada. Ateroesclerosis aórtica.